INFORME DE TC DE TÓRAX

HALLAZGOS:
Adecuado contraste a nivel de arteria pulmonar y ramas segmentarias. Defectos de llene periféricos compatibles con trombos en la rama interlobar derecha de la arteria pulmonar a nivel del hilio, ramas segmentarias derechas de morfología lineal y ramas segmentarias izquierdas. Trombosis completa en ramas para el lóbulo medio. No hay signos de vascularización de los trombos visibles. Las arterias ocluidas tienen igual o menor diámetro que el resto de las arterias visualizadas. Arteria pulmonar a nivel de la bifurcación de calibre normal, mide 27 mm. Cámaras cardiacas derechas aumentadas de tamaño, con relación VD/VI mayor a 1. Aorta de trayecto y calibre normal. Arterias bronquiales visibles no mayores de 2 mm. Árbol tráqueo-bronquial principal permeable. Pulmones bien insuflados, sin imágenes de condensación ni nódulos. Tenue patrón en mosaico del parénquima pulmonar. Escasas imágenes de enfisema centroacinar. No se observa derrame pleural. No se observa linfonodos mediastínicos aumentados de tamaño.

IMPRESIÓN:
Signos de trombroembolismo pulmonar crónico. Dilatación de cavidades derechas.